Tomografía computada de tórax
Hallazgos: Tráquea y bronquios principales permeables. Cambios postquirúrgicos de lobectomía inferior izquierda, con leve desviación de las estructuras mediastínicas a izquierda. No han aparecido nódulos pulmonares de aspecto sospechoso. No se observan imágenes de condensación. Superficies pleurales y pericardio sin alteraciones. Grandes vasos mediastínicos de calibre y trayecto conservados. Corazón de tamaño normal. No se identifican linfonodos mediastínicos ni axilares aumentados de tamaño. Linfonodo retropectoral derecho de 5 mm, sin variación. Esqueleto torácico sin lesiones de aspecto destructivo ni infiltrativo evidentes. Pequeño nódulo mamario derecho en cuadrante superoexterno de 8 mm.
Impresión: Control Ca pulmonar operado sin evidencia de recidiva torácica. Nódulo mamario derecho de carácter inespecífico, de estimarse necesario considerar estudio dirigido. Resto del examen sin variaciones.